TC DE TÓRAX
DESCRIPCIÓN DE HALLAZGOS: No se observan defectos de llene sugerentes de trombos a nivel de arteria pulmonar y ramas segmentarias..Arteria pulmonar a nivel de la bifurcación de calibre normal, mide 23 mm. Cámaras cardiacas de tamaño normal, sin desviación de septo y con relación VD/VI menor a 1. Grandes vasos mediastínicos de trayecto y calibre normales. Tráquea y bronquios principales permeables. Tapones mucosos en bronquios para língula y segmentos basales izquierdos. Condensaciones atelectásicas en segmentos basales posteriores de ambos lóbulos inferiores. Leve derrame pleural izquierdo de mayor cuantía que estudio anterior. No se observa linfonodos mediastínicos aumentados de tamaño. Elementos de artrodesis en la columna torácica proximal y columna dorso-lumbar. Lesiones líticas vertebrales, costales y esternales, sin cambios. Fractura del quinto arco costal derecho sin cambios.
IMPRESIÓN: Examen negativo para tromboembolismo pulmonar. Leve derrame pleural izquierdo de mayor cuantía que estudio previo. Condensaciones atelectásicas bibasales.